Tomografía computada de tórax

Descripción de hallazgos:
Examen técnicamente adecuado, con buena opacificación de la arteria pulmonar y sus ramas. No se observan defectos de llene en el árbol arterial pulmonar compatibles con trombos. Tronco de la arteria pulmonar de 27 mm de diámetro. Aumento de tamaño de ambas aurículas. No se observa derrame pericárdico. Grandes vasos mediastínicos de calibre y trayecto normal. Placas de ateroma calcificadas en aorta torácica y troncos supraaórticos. Linfonodos paratraqueales inferiores y subcarinales de hasta 10 mm. Superficies pleurales y pericardio sin alteraciones. Árbol traqueo-bronquial principal permeable. Pulmones sin imágenes de condensación. Nódulo sólido de 4 mm en el segmento superior del LID y de 5 mm en el segmento posterior del LSD. Opacidades nodulares subpleurales en vidrio esmerilado en el lóbulo inferior derecho. Atelectasias subsegmentarias bibasales. Esqueleto torácico sin lesiones traumáticas ni infiltrativas evidentes.

Impresión diagnóstica:
Examen sin evidencias de tromboembolismo pulmonar. Nódulos sólidos en el LSD y LID, indeterminados. Opacidades nodulares en LID, de posible origen inflamatorio-infeccioso. Cardiomegalia a expensas de crecimiento biauricular. Ateromatosis aórtica